Hallazgos:
Aorta torácica permeable, de trayecto algo tortuoso en su porción descendente. No se observa imágenes parietales espontáneamente hiperdensas ni flap de disección. Placas de ateroma hipodensas parietales, especialmente en el arco. Las medidas de la raíz de la aorta son (en mm): · Plano valvular: 23. · Región sinusal: 38. · Unión sinotubular: 26. · Aorta ascendente: 38. · Aorta descendente: 29. Tronco de la arteria pulmonar de calibre normal. Corazón de tamaño normal. Calcificaciones en arterias coronarias. Linfonodos mediastínicos e hiliares de tamaño normal. Vía aérea principal permeable. No se observa imágenes de condensación. No se observa derrame pleural ni neumotórax. Nódulo hipodenso tiroideo derecho de 11 mm.

Impresión:
Ateromatosis aórtica y de arterias coronarias. Nódulo tiroideo derecho.